TC DE TÓRAX

HALLAZGOS:
Árbol tráqueo-bronquial principal permeable. Grandes vasos mediastínicos de trayecto y calibre normal. Ateromatosis aórtica y de troncos supraaórticos. Pulmones sin imágenes de condensación. Nódulo bien definido de 4 mm en segmento basal lateral del lóbulo inferior izquierdo. No se observa derrame pleural. Linfonodos hiliares y mediastínicos de tamaño normal. Corazón de tamaño normal. La glándula tiroides se observa aumentada de tamaño y con nódulos en su espesor de hasta 16 mm. No se observan lesiones óseas.

IMPRESIÓN:
Pequeño nódulo pulmonar basal izquierdo de naturaleza indeterminada Bocio multinodular.